TC de tórax

Hallazgos:
Árbol tráqueo bronquial principal permeable. Pulmones sin imágenes de condensación ni nódulos mayores de 4 mm. No se observa derrame pleural. Neumotórax laminar derecho. Corazón de tamaño normal. Stent en arteria coronaria DA. Grandes vasos mediastínicos de trayecto y calibre normales. Placas de ateroma parcialmente calcificadas parietales aórticas. No se observan linfonodos mediastínicos aumentados de tamaño. Esqueleto torácico sin lesiones traumáticas ni infiltrativas evidentes.

Impresión:
Control de sarcoma retroperitoneal operado, sin evidencias de diseminación intratorácica. Neumotórax laminar derecho residual. Ateromatosis aórtica.